Descripción de hallazgos: Tráquea y bronquios principales permeables y de calibre normal. En el parénquima pulmonar no se observan nódulos ni focos de condensación. Opacidades basales posteriores de aspecto hipoventilatorio. Grandes vasos de configuración y calibre conservado. Corazón de tamaño normal. No se observan linfonodos hiliares o mediastínicos aumentados de tamaño. Superficies pleurales normales. No se observan alteraciones de la estructura ósea.
Impresión diagnóstica: Examen sin evidencias de diseminación secundaria intratorácica.